Hallazgos: Tráquea y bronquios principales permeables. No se observan focos de condensación pulmonar. Los nódulos no calcificados bilaterales visibles en el examen previo ya no son evidentes. Corazón de tamaño normal. Arteria pulmonar, ramas principales y segmentarias permeables y de calibre normal. No se observan adenopatías mediastínicas. No se observa derrame pleural ni pericárdico.
Impresión diagnóstica: Desaparición de nódulos pulmonares bilaterales.